Tomografía computada de tórax
Hallazgos: Tronco de arteria pulmonar y sus ramas lobares de calibre conservado y permeables, sin imágenes endoluminales sugerentes de trombo hasta sus ramas segmentarias. Aorta de calibre conservado y permeable con algunas placas de ateromatosis cálcica no oclusivas. Ramas supraaórticas de calibre conservado y permeables Traquea y bronquios principales de calibre conservado y permeables. Cavidades cardiacas de tamaño normal. Índice VD/VI menor a 1 No se observa derrame pericardico. Parénquima pulmonar de adecuada transparencia. Leve enfisema centrolobulillar, mayor en el lóbulo superior derecho. Pequeño nódulo de 5 mm en el segmento superior del lóbulo inferior derecho. No se observa derrame pleural ni neumotórax, Hernia hiatal por deslizamiento. IMPRESON TOMOGRÁFICA Examen sin evidencias de TEP. Leve enfisema centrolobulillar. Nódulo pulmonar derecho de naturaleza indeterminada. Hernia hiatal por deslizamiento.